Informe de TC de tórax
Hallazgos: Árbol traqueo bronquial principal permeable. Grandes vasos mediastínicos de calibre y trayecto normal. Pulmones adecuadamente insuflados sin imágenes de condensación. Nódulo de 4 mm en el segmento lateral del lóbulo inferior izquierdo, sin variación respecto a examen previo. No observo derrame pleural ni neumotórax. Linfonodos mediastínicos de tamaño normal. Corazón de tamaño normal. No se observa derrame pericárdico. Espondilosis dorsal.
Impresión diagnóstica: Nódulo pulmonar en lóbulo inferior izquierdo sin cambios.